Tomografía computada de tórax
Descripción de hallazgos: Árbol tráqueo bronquial principal permeable. Nódulo de 3 mm en el lóbulo superior derecho (imagen 107), sin cambios respecto a estudio previo. No se identifican nódulos sospechosos. No se observa focos de condensación. Superficies pleurales y pericardio sin alteraciones. Corazón de tamaño normal. Grandes vasos mediastínicos de calibre y trayecto conservado. Persiste adenopatía periesofágica de 20 x 22 mm. y medía 20 x 25 mm. Las adenopatías cervicales inferiores bilaterales 21 mm. y 13 mm. (previamente medían 25 y 14 mm.) a derecha e izquierda respectivamente. Esófago de pared algo engrosada con contenido líquido. Esqueleto torácico sin lesiones infiltrativas. Reservorio de quimioterapia pectoral izquierdo con extremo distal insinuado en aurícula derecha.
Impresión: Adenopatías periesofágica de leve menor tamaño. Adenopatías cervicales de leve menor tamaño.